INFORME DE TC DE TÓRAX

HALLAZGOS:
Árbol traqueo-bronquial principal permeable. Pulmones adecuadamente insuflados, sin imágenes de condensación ni nódulos. Superficies pleurales y pericardio sin alteraciones. Corazón de tamaño normal. Grandes vasos mediastínicos de trayecto y calibre normales. No se observan linfonodos mediastínicos aumentados de tamaño. Múltiples lesiones líticas vertebrales, costales, esternón, escápulas y clavícula derecha, la mayor de ellas compromete el arco posterior de la segunda costilla derecha, de aproximadamente 24 mm.

IMPRESIÓN:
Múltiples lesiones líticas vertebrales, costales, esternón, escápulas y clavícula derecha compatible con implantes secundarios.